Descripción de hallazgos: Árbol traqueo-bronquial principal permeable. No se observan imágenes de condensación. Nódulo solido de 5 mm del segmento lateral del lóbulo medio, sin cambios. No han aparecido nuevos nódulos. Superficies pleurales y pericardio sin alteraciones. Corazón de tamaño normal. Grandes vasos mediastínicos de trayecto y calibre normales. Ateromatosis aortica leve. No se observan linfonodos mediastínicos mayores de 10 mm. Linfonodo de 6 mm en eje menor, en región yugular baja izquierda, sin cambios. Esqueleto torácico sin lesiones infiltrativas evidentes.
Impresión: Nódulo pulmonar del lóbulo medio estable.